Hallazgos: Tráquea y bronquios principales permeables. Engrosamiento bronquial leve, más evidente hacia los segmentos basales. Enfisema pulmonar de predominio centrolobulillar mayor en la regiones superiores. No se observan focos de condensación. Pequeñas opacidades nodulares parenquimatosas peribronquiales en lóbulo medio. No se observan nódulos sospechosos. Opacidades en banda bilaterales, de aspecto atelectásico en los lóbulos inferiores. Disminución global de volumen del lóbulo inferior derecho. Dilatación del tronco de la arteria pulmonar y de la aorta ascendente, que miden 32 y 44 mm respectivamente. La aorta descendente mide 33 mm. Los restantes vasos mediastínicos son de calibre y trayecto conservados. Placas ateromatosas calcificadas en aorta y vasos supra-aorticos. Corazón aumentado de tamaño. Calcificaciones en vasos coronarios. Pericardio sin alteraciones. Derrame pleural laminar derecho. Calcificación pleural en pared anterior del lóbulo superior derecho, de aspecto cicatricial. No se observan adenopatías mediastínicas o hiliares. Esqueleto torácico sin lesiones de aspecto agresivo. Cambios degenerativos en columna dorsal y articulación glenohumeral derecha.
Impresión diagnóstica: Enfisema pulmonar. Pequeñas opacidades nodulares parenquimatosas en el lóbulo medio, de aspecto inflamatorio - infeccioso. Derrame pleural laminar derecho. Cardiomegalia. Dilatación del tronco de la arteria pulmonar, que sugiere hipertensión pulmonar. Dilatación de la aorta ascendente. Ateromatosis aortocoronaria.